Informe de TC de tórax
Hallazgos: Vía aérea principal permeable. Engrosamiento difuso de las paredes bronquiales. No se observa focos de condensación ni nódulos pulmonares sospechosos. Bandas atelectásicas bibasales. No se identifica derrame pleural. Superficie pleural lisa. Grandes vasos mediastínicos permeables y de calibre conservado. Corazón de tamaño normal, no se observa derrame pericárdico. Linfonodos mediastínicos de tamaño normal. Hernia hiatal por deslizamiento. Esqueleto torácico sin lesiones infiltrativas, traumáticas.
Impresión diagnóstica: Hernia hiatal.